Tomografía computada de tórax
Descripción de hallazgos: Artefactos de movimiento que degradan la calidad de la imagen. Árbol traqueo-bronquial principal permeable. Focos de condensación multifocales, de distribución central y periférica, de predominio en lóbulos superiores, algunas con patron perilobulillar, asociado engrosamiento intersticial peribroncovascular. Condensación en el lóbulo inferior derecho con compromiso principalmente de segmentos basales. . No se observan nodulos pulmonares sospechosos. Derrame pleural bilateral, moderado a derecha y leve a izquierda. Grandes vasos mediastínicos sin alteraciones. Calcificaciones parietales aórticas y troncos supraaórticos. Corazón aumentado de tamaño con crecimiento auricular izquierdo. Calcificaciones valvulares aórtica y mitral. Leve derrame pericardico. Linfonodos mediastínicos de hasta 10 mm paratraqueales inferiores. Esqueleto torácico sin lesiones.
Impresión: Signos de edema intersticial. Foco de condensación basal derecha con aspecto de neumonia. Los focos de condensaciones superiores posiblemente están en el mismo contexto infeccioso o relacionados al edema. Derrame pleural bilateral, mayor a derecha. Corazón aumentado de tamaño con crecimiento auricular izquierdo y calcificaciones válvulas aortica y mitral. Leve derrame pericardico. Ateromatosis calcica aortica y troncos supraaórticos.